Descripción de hallazgos: Árbol traqueobronquial principal permeable. Persiste un patrón de atenuación en mosaico, con vidrio esmerilado y retículo intralobulillar de distribución predominantemente peribroncovascular, con bronquiectasias y bronquiolectasias (como manifestación de fibrosis), asociado a algunas densidades centrolobulillares y pequeños quistes distribuidos en ambos pulmones. El compromiso es tanto de lóbulos superiores como inferiores. No se observan imágenes de condensación ni derrame pleural. Superficies pleurales y pericardio sin alteraciones. Grandes vasos de trayecto normal. Arteria pulmonar de 29 mm de diámetro. No se observan linfonodos mediastínicos aumentado de tamaño.
Impresión: Enfermedad pulmonar difusa con elementos de fibrosis, con patrón inconsistente con UIP, sin cambios significativos. La distribución peribroncovascular, compromiso de los lóbulos superiores y presencia de algunos quistes es sugerente de Neumonitis por hipersensibilidad. Otra condición en la que se presenta fibrosis de distribución peribroncovascular es en enfermedad pulmonar asociada a colagenopatías.